Hallazgos: Vía aérea principal permeable. Tubo orotraqueal a 3.3 cm de la carina. Algunas áreas de vidrio esmerilado asociadas a engrosamiento de paredes bronquiales e imágenes de impactación mucosa y atelectasias subsegmentarias en el segmento apical del LSD. Atelectasias subsegmentarias bibasales. No se observa nódulos sospechosos. Corazón de tamaño normal. Grandes vasos mediastínicos de trayecto y calibre normales. El tronco de la arteria pulmonar mide 25 mm. No se observa adenopatías hiliares, mediastínicas ni axilares. Superficies pleurales y pericardio sin alteraciones. Fractura del cuello humeral derecha antigua, con desplazamiento de la cabeza humeral. Resto de esqueleto óseo visualizado sin evidencia de lesiones óseas traumáticas ni destructivas.
Impresión: Algunas áreas de vidrio esmerilado en el lóbulo superior derecho, posiblemente de origen inflamatorio infeccioso. Atelectasias subsegmentarias bibasales.